Tomografía computada de tórax
Hallazgos: Se obtiene contraste adecuada de la arteria pulmonar y sus ramas. No se observa defectos de llene sugerentes de trombo. Cámaras cardiacas de tamaño normal. No se observa derrame pericárdico. No se observa derrame pleural ni neumotórax. El árbol traqueobronquial principal se observa permeable. Bandas atelectásicas subsegmentarias en ambos lóbulos inferiores.
Impresión: Examen negativo para tromboembolismo pulmonar.